TOMOGRAFÍA COMPUTADA DE TÓRAX

HALLAZGOS:
Artefacto de hipoinsuflación y movimiento respiratorio. Árbol traqueo-bronquial principal permeable. Focos de relleno alveolar bilaterales con compromiso predominante en base de ambos lóbulos inferiores y otros pequeños focos que contactan las cisuras mayor y menor a derecha, en relación a los segmentos basal posterior del lóbulo superior derecho y segmento lateral del lóbulo medio. También se observan numerosas opacidades nodulares centrolobulillares multifocales, algunas con tendencia a confluir, de predominio en ambos lóbulos inferiores, lóbulo medio y lóbulo superior derecho. Leve derrame pleural derecho y laminar izquierdo. Pericardio sin alteraciones. Corazón de tamaño normal. Calcificaciones en vasos coronarios. Grandes vasos mediastínicos de calibre conservado. Placas de ateromas calcificadas aórticas y en los vasos supraaórticos. Adenopatía hiliar derecha de 12 mm. No identifico otros linfonodos mediastínicos mayores de 10 mm. Esqueleto torácico sin lesiones destructivas. Cambios degenerativos dorsolumbares. Sonda enteral avanzada infradiafragmática.

IMPRESIÓN:
Focos de relleno alveolar y nódulos centrolobulillares multifocales de aspecto infeccioso inflamatorio. Leve derrame pleural bilateral. Ateromatosis aortocoronaria y de vasos supraaórticos.